Tomografía computada de tórax

Hallazgos:
Examen limitado por artefacto de movimiento respiratorio. Se obtiene adecuada representación del tronco y las ramas segmentarias de la arteria pulmonar, la que es de calibre normal a nivel de su tronco principal. Mide 23mm. No se identifica imágenes categóricas que sugieran la presencia de trombos. Linfonodos mediastínicos de hasta 7mm en su eje menor. Corazón de tamaño normal. Calcificaciones en arterias coronarias. No se observa derrame pericárdico. La relación entre el diámetro del ventrículo derecho y el ventrículo izquierdo es menor a 1. Aorta torácica de calibre conservado con placas parietales ateromatosas cálcicas. Árbol traqueo bronquial principal de calibre conservado, permeable. Pulmones hipo ventilados con algunas opacidades parenquimatosas confluentes en la base derecha No se observa derrame pleural ni neumotórax. Engrosamiento parietal concéntrico del esófago en toda su extensión, más evidente en su tercio distal.

Impresión:
Examen negativo para tromboembolismo pulmonar hasta el nivel segmentario. Imágenes de relleno alveolar en la base derecha Engrosamiento parietal esofágico que se sugiere estudiar de manera dirigida. Ateromatosis aórtica y coronaria.